Informe de TC de tórax

Hallazgos:
Traquea y bronquios principales permeables. Engrosamiento parietal difuso de la vía aérea, mayor en las regiones inferiores. Atelectasia parcial del lóbulo medio y atelectasias subsegmentarias en lóbulo medio, língula y lóbulo inferior izquierdo. Moderado enfisema centrolobulillar bilateral, más acentuado en los lóbulos superiores. En el segmento basal medial derecho se identifica un nódulo sólido de 4 mm. No se aprecia condensaciones. Corazón de tamaño normal. Pericardio sin alteraciones. Grandes vasos mediastínicos de trayecto y calibre normales. El tronco de la arteria pulmonar mide 24 mm. Placas de ateroma en aorta, ramas principales y arterias coronarias. No se identifican linfonodos mediastínicos mayores de 10 mm. Alambres de esternotomía indemnes y continuos. No se visualizan lesiones óseas destructivas. Pequeña hernia hiatal por deslizamiento. Aerobilia intra y extrahepática. Lesión hepática hipodensa en el segmento VI de 10 mm.

Impresión:
Moderado enfisema pulmonar. Signos de enfermedad inflamatoria de la vía aérea. Atelectasia parcial del lóbulo medio. Nódulo sólido en el lóbulo inferior derecho de naturaleza indeterminada. Ateroesclerosis aortocoronaria. Pequeña hernia hiatal.